Informe de TC de tórax

Hallazgos:
Vía aérea principal permeable. Significativo aumento del compromiso pulmonar bilateral, actualmente corresponde a extenso vidrio esmerilado confluente peribroncovascular, con leve respeto de la periferia pulmonar, que comprometen casi la totalidad del parénquima y a algunas condensaciones peribroncovasculares en los lóbulos inferiores. Se ha resuelto el derrame pleural. No se observa neumotórax. Corazón y vasos del mediastino sin cambios, leve derrame pericárdico. Se ha retirado el catéter central derecho y se ha instalado un catéter central periférico izquierdo con extremo distal en vena cava superior. No se observan linfonodos mayores de 10 mm. Resto del examen sin nuevos hallazgos que consignar.

Impresión:
Extenso compromiso pulmonar multifocal, mayor que en examen previo. Además de la infección, dados los antecedentes, considerar entre las posibilidades diagnósticas hemorragia alveolar y edema (TRALI).